TC DE TÓRAX

DESCRIPCIÓN DE HALLAZGOS:
Tráquea y bronquios fuentes permeables. Grandes vasos mediastínicos de calibre y trayecto conservado. Pulmones bien insuflados. No se observan condensaciones. Nódulos pulmonares. - Nódulo sólido de 3 mm. en segmento anterior del lóbulo superior derecho. - Dos nódulos sólidos de 4 y 2 mm. en segmento apical del lóbulo superior izquierdo. - Nódulo de 4 mm. sólido en segmento anterior del lóbulo superior izquierdo. Superficies pleurales sin alteraciones. Corazón de tamaño conservado. No se observan linfonodos mediastínicos aumentados de tamaño. Dos nódulos tiroídeos en lóbulo tiroídeo derecho de aproximadamente 1 cm. Dilatación del esófago.

IMPRESIÓN:
Nódulos pulmonares de aspecto indeterminado.